INFORME DE TC DE TÓRAX

HALLAZGOS:
Árbol traqueo-bronquial principal permeable. Pulmones adecuadamente insuflados, sin imágenes de condensación ni nódulos sospechosos. Superficies pleurales y pericardio sin alteraciones. Corazón de tamaño normal. Grandes vasos mediastínicos de trayecto y calibre normales. No se observa linfonodos mediastínicos aumentados de tamaño. Presencia de tejido tímico en mediastino anterior. Esqueleto torácico sin evidencia de lesiones destructivas. Pequeños cuerpos óseos corticados adyacentes a las apófisis espinosas dorsales medias. Leves cambios degenerativos de la columna dorsolumbar.

IMPRESIÓN:
Sin hallazgos de significado patológico.